Informe de TC de tórax

Descripción de hallazgos:
Vía aérea principal permeable. Leve dilatación bronquial en lóbulos inferiores, mayor a derecha. Atelectasia subsegmentaria basal derecha. No se observa imágenes de condensación ni nódulos pulmonares mayores de 6 mm. Superficies pleurales y pericardio sin alteraciones. Corazón de tamaño normal. Trombo central a nivel el origen de las arterias pulmonares para los segmentos apical y anterior del lóbulo superior derecho, con extensión ramas subsegmentarias apicales. Se identifican otros trombos centrales en arterias para los segmentos medial y lateral del lóbulo medio, superior del lóbulo inferior derecho y subsegmentarias del basal anterior del mismo lóbulo Ateromatosis aórtica con algunas placas calcificadas. Tronco arteria pulmonar de calibre normal. No se observan linfonodos mediastínicos aumentados de tamaño. Esqueleto torácico sin lesiones infiltrativas. Hernia diafragmática posterior derecha con contenido adiposo.

Impresión:
Tromboembolismo pulmonar segmentario y subsegmentario derecho de aspecto reciente, sin signos de sobrecarga ventricular derecha.. Ateromatosis aórtica.